Informe de TC de tórax
Hallazgos: Árbol traqueo-bronquial principal permeable. Dos opacidades nodulares mal definidas de 9 y 10 mm, ubicadas en el segmento basal posterior del lóbulo inferior derecho, no visualizadas en estudio previo. También han aparecido dos nódulos sólidos de 5 y 3 mm en los segmentos basal lateral y basal posterior del mismo lóbulo (imágenes 186 y 192). Pequeños nodulillos subpleurales bilaterales, inespecíficos y sin cambios. Superficies pleurales y pericardio sin alteraciones. Corazón de tamaño normal. Grandes vasos mediastínicos de trayecto y calibre normales. Ateromatosis cálcica aórtica. No se observa adenopatías mediastínicas. Espondilosis dorsal. No se identifica lesiones óseas infiltrativas. Reservorio de quimioterapia en hemitórax izquierdo, con extremo distal en vena cava superior. Hernia hiatal por deslizamiento, con fondo gástrico ascendido al tórax.
Impresión: Aparición de pequeños nódulos y opacidades nodulares en el lóbulo inferior derecho. Ateromatosis aórtica. Hernia hiatal.